Informe de TC de tórax
Descripción de hallazgos: Tráquea y bronquios principales permeables. Pulmones bien insuflados, sin imágenes de condensación. Opacidades reticulares tenues supleurales basales de predominio izquierdo sin cambios significativos. Leve engrosamiento septal bilateral. Nódulo sólido bilobulado de 10 x 8 mm en segmento basal lateral izquierdo (imagen 184), sin cambios. Nódulo de 4 mm en el segmento apicoposterior de lóbulo superior izquierdo (imagen 76), también sin cambios. Micronódulos periféricos en los lóbulos superiores, mayores a derecha, posiblemente en relación con hábito tabáquico. Nódulos calcificados bilaterales, benignos. Los nódulos descritos no presentan cambios significativos. Enfisema centrolobulillar aislado. No se observa derrame pleural. Corazón de tamaño normal. Leve derrame pericárdico. No se observan linfonodos mediastínicos mayores de 10 mm. Esqueleto torácico sin lesiones traumáticas ni destructivas. Leve aumento de tamaño del lóbulo tiroideo derecho. Vesícula con imagen sugerente de barro biliar y posible colelitiasis.
Impresión diagnóstica: Nódulos pulmonares izquierdos sin cambios. Leve derrame pericárdico. Signos de enfermedad pulmonar intersticial leve.